TC de tórax

Descripción de hallazgos:
Fenómenos de impactación mucosa en bronquios subsegmentarios. Grandes vasos mediastínicos de trayecto y calibre normales. Placas de ateroma calcificadas en aorta y arterias coronarias. Enfisema paraseptal y centrolobulillar, que predomina el lóbulos superiores. Cambios fibrosos de predominio en los lóbulos superiores y medio asociadas a disminución de volumen. Bronquiectasias por tracción en la periferia de los lóbulos inferiores, lóbulo medio y língula en relación a las áreas de fibrosis. Han disminuido las áreas de relleno alveolar visualizadas previamente y que sugerían focos de neumonia organizada. Bronquiectasias en lóbulo medio, língula y lóbulo inferiores sin relación directa con los focos fibrosos periféricos. Nódulo subpleural en el segmento lateral del lóbulo medio, que actualmente mide 8 mm (previo 8 mm). Los restantes pequeños nódulos pulmonares menores de 4 mm no presentan variaciones significativas. No se observa derrame pleural ni neumotórax. Linfonodos mediastínicos sin cambios. Corazón de tamaño normal. Acentuación de la cifosis dorsal.

Impresión:
Cambios fibrosos pulmonares bilaterales. Disminución del compromiso alveolar visible en estudios previos Bronquiectasias bilaterales sin variaciones. Enfisema pulmonar. Nódulo pulmonar derecho de 8 mm sin cambios.